TC de tórax
Hallazgos: Tráquea y bronquios principales permeables. Persiste una opacidad en vidrio esmerilado en la língula, de aproximadamente 6 mm., que no variado respecto a control previo. Ha aparecido una banda ateletásica que compromete el segmento basal posterior del lóbulo inferior derecho. No se observa nuevos nódulos pulmonares. Derrame pleural bilateral, de leve cuantía, no evidente en estudio previo. En el mediastino no se observa adenopatías. Estructuras vasculares mediastínicas de calibre normal. Calcificaciones en el arco aórtico, aorta descendente y arterias coronarias. Corazón de tamaño normal, sin alteraciones pericárdicas. Se observa fractura de los arcos anteriores de la sexta, séptima y octava costillas a izquierda, no evidente en estudio previo, y con algunos signos de incipiente consolidación.
Impresión diagnóstica: Control de Ca de páncreas. No se observa nuevos nódulos pulmonares. Pequeña opacidad de la língula, estable. Derrame pleural bilateral no evidente en estudio previo. Fracturas costales de arcos anteriores bajos a izquierda.